Informe de TC de tórax

Descripción de hallazgos:
Las medidas de la aorta son las siguientes: SEGMENTO Medida (mm) Anillo valvular 24 Porción sinusal 33 Unión sinotubular 26 Aorta ascendente proximal 30 Aorta ascendente distal 29 Cayado aórtico 21 Istmo 20 Aorta descendente 20 Troncos supraaórticos normales.. Grandes vasos mediastínicos de trayecto y calibre normal. Arteria pulmonar de 24 mm a nivel del tronco. Corazón de tamaño normal. No se observa derrame pericárdico.. Árbol tráqueo-bronquial principal permeable. Pulmones bien insuflados, sin focos de condensación. Nódulo periferico en el segmento posterior del lóbulo superior derecho de 3 mm y otro de 3 mm en el segmento superior del lóbulo inferior derecho. Banda atelectásica basal posterior izquierda. No se observan linfonodos mediastínicos aumentados de tamaño.

Impresión diagnóstica:
Examen sin alteraciones de la aorta. Pequeños nodulos pulmonares en lobulos superior e inferior derechos de naturaleza indeterminada.